Tomografía computada de tórax
Hallazgos: Árbol traqueo-bronquial principal permeable. No se observa imágenes de condensación. Pequeños nódulos calcificados pulmonares derechos, benignos. Opacidades en vidrio esmerilado peribroncovasculares en los segmentos basales del lóbulo inferior izquierdo. Nódulo en vidrio esmerilado de 12 mm en el segmento apicoposterior de lóbulo superior izquierdo (imagen 144, serie 3). Leve engrosamiento septal liso de los lóbulos inferiores. Leve derrame pleural derecho. Cardiomegalia, a expensas de las cámaras izquierdas. Calcificaciones coronarias y en el anillo mitral. Mínima cantidad de líquido pericárdico. Tronco de arteria pulmonar de calibre normal. Aorta ascendente mide 44 mm. Linfonodos mediastínicos paratraqueales superiores derechos e inferiores bilaterales levemente aumentados de tamaño hasta 12 mm. Esqueleto torácico sin lesiones traumáticas ni infiltrativas evidentes. Marcapasos en hemitórax izquierdo con electrodos con extremos en aurícula y ventrículo derechos. Líquido libre peritoneal perihepático y periesplénico leve.
Impresión diagnóstica: Opacidades en vidrio esmerilado en el lóbulo inferior izquierdo, que pueden ser de origen inflamatorio. Algunos signos de edema pulmonar. Nódulo en vidrio esmerilado en lóbulo superior izquierdo de naturaleza indeterminada. Se sugiere controlar en 3 meses. Adenopatías mediastínicas. Dilatación de aorta ascendente. Ateromatosis coronaria. Cardiomegalia. Leve derrame pleural derecho y leve ascitis.